Informe de TC de tórax
Hallazgos: Árbol tráqueo-bronquial principal permeable. No se observan imágenes de condensación. Nódulos sólidos bilaterales en las siguientes ubicaciones: Segmento apical del LSD de 10 mm (imagen 28). Segmento basal lateral del LII de 5 mm (imagen 126). Nódulo alargado de 14 x 4 mm en LID (imagen 113). Nódulos calcificados bilaterales. Banda parenquimatosa retráctil, cicatricial del LSD. Superficies pleurales y pericardio sin alteraciones. Corazón de tamaño normal. Grandes vasos mediastínicos de calibre y trayecto conservado. Placas ateromatosas calcificadas de pared aórtica. No se observan adenopatías mediastínicas aumentadas de tamaño. Lesión lítica del cuerpo vertebral de L1 de 27 mm de aspecto agresivo. Pequeño hemangioma de cuerpo vertebral D6.
Impresión: Nódulos pulmonares sugerentes de implantes secundarios. Lesión osteolítica de cuerpo vertebral L1 de aspecto agresivo.